Tomografía computada de tórax

Hallazgos:
Tráquea y bronquios principales permeables, de calibre conservado. Patrón de mosaico de perfusión que se acentúa en imágenes postespiratorias. Bronquiectasias en lóbulo medio, una de ellas comunicada con imagen cavitada de 24 mm ubicada en mediastino anterior, la que estaba presente en examen previo. Esta cavidad presenta paredes lisas, gruesas y con algunas calcificaciones, sin contenido, en igual condición que en estudio anterior. Arteria pulmonar de calibre aumentado, mide 36 mm, sin variaciones significativas. Aorta de calibre normal, con algunas calcificaciones parietales. Linfonodos mediastínicos levemente aumentados de tamaño. Corazón aumentado de tamaño. Pleura y pericardio sin alteraciones. Estructura ósea sin hallazgos significativos.

Impresión diagnóstica:
Imagen cavitada en mediastino anterior, comunicada al parénquima pulmonar a través de bronquiectasia del lóbulo medio, sin cambios respecto a examen previo. Signos de hipertensión pulmonar. Cardiomegalia. Signos de bronquiolitis con patrón de mosaico.